TC de tórax

Hallazgos:
Tráquea y bronquios principales permeables y de calibre normal. Campos pulmonares sin focos de condensación ni nódulos sospechosos. Atelectasias segmentarias basal derecha y lingular. Linfonodos mediastínicos e hiliares de tamaño normal. No se demuestra adenopatias. Aorta y arteria pulmonar permeables, de calibre conservado. Falta de representación de la vena yugular y del tronco venoso braquiocefálico a izquierda, sin cambios. Corazón de tamaño normal. Leve derrame pericárdico, algo menor que en el examen previo. Reservorio de quimioterapia en pared torácica anterior izquierda con catéter con extremo en vena cava superior. Hernia hiatal por deslizamiento y hernia diafragmática posterior derecha con contenido adiposo, sin cambios.

Impresión diagnóstica:
Examen sin variaciones significativas respecto a estudio previo.